TC de tórax
Hallazgos: Vía aérea principal permeable. No se observa focos de condensación ni nódulos pulmonares mayores de 3 mm. Opacidad plana periférica lingular, sin cambios. Nódulo calcificado en el lóbulo superior izquierdo, benigno. No se observa derrame pleural. Superficies pleurales lisas. Grandes vasos mediastínicos de calibre y trayecto conservados. Corazón de tamaño normal. Linfonodos mediastínicos de tamaño normal. Imagen nodular hipodensa tiroídea izquierda, sin variaciones.
Impresión: Pequeño nódulo tiroídeo izquierdo.